Tomografía computada de tórax
Antecedentes: Síndrome febril, sospecha de neumonía basal izquierda, trasplante hepático reciente (12 de diciembre), cirrosis por NASH. Se cuenta con radiografías previas.
Descripción de hallazgos: Vía aérea principal permeable. No se observa focos de condensación. Tenue vidrio esmerilado perihiliar bilateral de predominio en lóbulos superiores. Leve enfisema pulmonar centrolobulillar. Nodulillos subpleurales bibasales, inespecíficos. Leve derrame pleural bilateral algo mayor a derecha. No se observa neumotórax. Grandes vasos mediastínicos permeables. Placas de ateroma calcificadas parietales aórticas. Corazón de tamaño algo aumentado, especialmente la aurícula izquierda, sin derrame pericárdico. Varices periesofágicas. Algunos linfonodos mediastínicos menores de 10 mm. Linfonodos hiliares derechos de hasta 9 mm. Esqueleto torácico sin lesiones de tipo infiltrativo.
Impresión: Vidrio esmerilado perihiliar bilateral, posiblemente en contexto de edema pulmonar en resolución, parece menos probable origen inflamatorio. Derrame pleural bilateral leve mayor a derecha. Leve enfisema pulmonar. Ateromatosis aórtica.